Descripción de hallazgos:
Tubo endotraqueal con extremo distal a 22 mm de la carina. Discreta disminución de las opacidades en vidrio esmerilado. Se mantienen nódulos pulmonares sin cambios. No se observa derrame pleural. Atelectasias en banda en ambos lóbulos inferiores. Quiste subpleural derecho de 15 mm en su diámetro mayor, adyacente a atelectasias del lóbulo inferior derecho. No se observa neumotórax. Catéter yugular derecho y sonda enteral sin cambios. Resto sin cambios significativos respecto a estudio previo.

Impresión:
Atelectasias basales. Disminución de las áreas de opacidad en vidrio esmerilado.